TC de tórax

Descripción de hallazgos:
Discreta deformidad de la jaula torácica secundaria a escoliosis dorsal dextroconvexa. Arbol traqueo-bronquial principal permeable. Grandes vasos mediastínicos de trayecto y calibre normal. Pulmones bien insuflados, sin sombras de condensación ni nódulos. No se observa derrame pleural. No se observa linfonodos mediastínicos aumentados de tamaño. Corazón de tamaño normal.